Descripción de hallazgos:
Arbol traqueobronquial principal permeable. } Impactación mucosa en bronquio subsegmentario del lóbulo medio. Opacidad nodular de 2 mm en la língula (imagen 144), que también podría corresponder a pequeña imagen de impactación. No se observan focos de condensación ni nódulos pulmonares mayores de 4 mm. Nódulo subpleural de 4mm en lóbulo medio (imagen 169) y de morfología poligonal, con aspecto de linfonodo intrapulmonar. Superficies pleurales y pericardio sin alteraciones. Mínima cantidad de líquido pericárdico. Grandes vasos mediastínicos de trayecto y calibre normal. Como variante anatómica la arteria vertebral izquierda nace del arco aórtico y es de aspecto hipoplásico. Finas calcificaciones en región sinusal aórtica. Corazón de tamaño normal. No se observan linfonodos mediastínicos mayores de 10 mm. Esqueleto óseo torácico sin lesiones de aspecto agresivo evidentes.

Impresión:
Estudios sin evidencia de diseminación de primario conocido.